TC de tórax

Hallazgos:
Aorta torácica de trayecto conservado en todos sus segmentos. Medidas de la aorta: Segmento Medida (mm) Anillo valvular aórtico 25 x 14 Porción sinusal 30 Unión sino-tubular 26 Aorta ascendente proximal 30 Aorta ascendente distal 31 Arco aórtico pre tronco arterial braquicefalico 28 Diámetro lumen stent 16 Aorta post stent Aorta a la altura del tronco celíaco 34 18 Aorta a la altura de la arteria mesentérica superior 18 Aorta a la altura de las arterias renales 15 Aorta infrarrenal 14 El arco aórtico presenta origen conjunto del tronco innominado y carótida común izquierda, que son permeables, al igual que la subclavia izquierda. Inmediatamente posterior a la subclavia izquierda se encuentra posicionados un stent, adecuadamente expandido y con elementos indemnes, lumen permeable. Tronco de la arteria pulmonar de 24 mm de diámetro. Corazón de tamaño normal. Linfonodos mediastínicos de tamaño normal. Superficies pleurales y pericardio sin alteraciones. Árbol traqueo-bronquial principal permeable. Pulmones adecuadamente insuflados, sin imágenes de condensación. Esqueleto torácico sin lesiones.

Impresión diagnóstica:
Control satisfactorio de coartación aórtica tratada, sin signos de complicación. Dilatación de aorta descendente post stent.